TC DE TÓRAX

HALLAZGOS:
Árbol traqueo-bronquial principal permeable, con alguna secreciones. Pequeño traqueocele posterosuperior derecho, sin cambios Persisten las secuelas parenquimatosas en contexto de radioterapia, caracterizados por disminución de volumen, bronquiectasias y áreas reticulares con respeto subpleural en ambos lóbulos inferiores, de predominio a izquierda, y en el aspecto inferior paracardíaco del lóbulo superior izquierdo, las cuales impresionan de mayor cuantía respecto a estudio previo. A derecha, se identifican dos nódulos calcificados en los segmentos basal posterior del lóbulo inferior y posterior del lóbulo superior, de 5 y 2 mm respectivamente, sin cambios. No se identifican nódulos sospechosos No se observa focos de condensación. No se observa engrosamiento ni derrame pleural. Tampoco hay signos de neumotórax. Corazón de tamaño normal. No se observa engrosamiento ni derrame pericárdico. Grandes vasos mediastínicos de trayecto conservado, con dilatación del tronco de la arteria pulmonar, la cual alcanza 33 mm de diámetro. El resto de los vasos mediastínicos son de calibre normal. Ateromatosis calcificada aorto-coronaria y en el origen de los troncos supraaórticos y las ramas viscerales abdominales. Ascenso colónico en mediastino anterior, concordante con cambios postquirúrgicos esofágicos, sin variaciones significativas respecto a estudio previo. No se observan masas ni adenopatías asociadas. Algunos linfonodos mediastínicos calcificados. Fractura por aplastamiento del cuerpo vertebral T11, que impresiona dada el contexto de osteopenia. Moderados cambios degenerativos de la columna dorsolumbar.

IMPRESIÓN DIAGNÓSTICA:
Examen sin evidencia radiológica de recidiva de cáncer de esófago operado. Secuelas parenquimatosas en localizaciones descritas, en contexto de radioterapia. Dilatación del tronco arterial pulmonar. Ateromatosis calcificada aorto-coronaria. Fractura flexo compresiva del cuerpo vertebral de T11.